TC de tórax
Hallazgos: Vía aérea principal permeable. Tubo traqueal en posición baja, a 15 mm de la carina. Atelectasia de gran parte de los lóbulos inferiores. Focos de condensación que comprometen los segmentos posterior del lóbulo superior derecho, basales anterior y lateral del lóbulo inferior derecho y basal anteromedial del lóbulo inferior izquierdo, así como en la língula. Otros pequeños focos de relleno alveolar parcheados en los lóbulos superiores. Mínimo engrosamiento septal en el lóbulo superior izquierdo. Leve derrame pleural bilateral. Grandes vasos mediastínicos permeables y de calibre conservado. Corazón de tamaño normal, no se observa derrame pericárdico. Glándula tiroides heterogénea. Adenopatías supraclaviculares izquierdas, axilares y retropectorales izquierdas, hiliares izquierdas, paracardíacas derechas y en cadenas mamarias internas bilaterales de hasta 20 mm. Signos de edema del tejido adiposo de la pared toracoabdominal. Prótesis mamaria derecha. Compromiso osteoblástico difuso del esqueleto torácico, con una fractura con signos de consolidación en evolución del sexto arco costal lateral izquierdo.
Impresión: Focos de condensación bilaterales, según lo descrito. Atelectasia de lóbulos inferiores. Adenopatías multicompartimentales y compromiso osteoblástico difuso, de aspecto secundario. Leve derrame pleural bilateral. Tubo traqueal en posición baja.